Informe de TC de tórax

Descripción de hallazgos:
Pulmones sin imágenes de condensación ni nódulos sospechosos. Escasas áreas de vidrio esmerilado peribroncovascualares en lóbulos superiores. Disminución de volumen global en el lóbulo inferior izquierdo y atelectasia subsegmentaria. Opacidades lineales bibasales que corresponden a lesiones cicatriciales o atelectasias. Derrame pleural laminar bilateral. Corazón levemente aumentado de tamaño. Pericardio sin alteraciones. Ateromatosis calcificada aortica, de vasos supraaórticos y coronaria. Grandes vasos mediastínicos de trayecto y calibre normales. No se observan linfonodos mediastínicos aumentados de tamaño. Resalte cortical húmero derecho, compatible con fractura conocida.

Impresión:
Examen sin hallazgos sugerentes de enfermedad intersticial. Escaso componente en vidrio esmerilado y engrosamiento bronquial de aspecto inflamatorio. Derrame pleural marginal bilateral. Cardiomegalia. Ateromatosis aortica y coronaria.